TC DE TÓRAX
ANTECEDENTES CLÍNICOS: Tabaquismo crónico. Artritis reumatoidea tratamiento. Usuaria de metotrexato.
HALLAZGOS: Tráquea y bronquios permeable, de calibre conservado. Parénquima pulmonar sin focos de condensación ni nódulos sospechosos. No se observan signos de enfermedad pulmonar intersticial. Superficies pleurales normales, sin derrame. Aorta torácica y arteria pulmonar de calibre conservado. Corazón de tamaño normal. No se observan adenopatías hiliares o mediastínicas. Linfonodos cervicales inferiores y axilares normales. Estructura ósea sin lesiones destructivas o infiltrativas.
IMPRESIÓN: Examen sin hallazgos significativos.